HALLAZGOS:
Vía aérea principal permeable. No se observa focos de condensación ni nódulos pulmonares mayores de 4 mm. No se observa derrame pleural. Grandes vasos mediastínicos de claibre y trayecto normales. Corazón de tamaño normal. No se observa masas ni nódulos en el mediastino. Linfonodos mediastínicos de tamaño normal. Nódulo supra renal izquierdo con densidad de menos 4 UH, que mide 17 mm. Calcificación en el lumen vesicular. Esqueleto torácico sin lesiones destructivas.

IMPRESIÓN:
Tomográfica computada de tórax, sin hallazgos patológicos. Nódulo supra renal izquierdo con caracteres de adenoma. Colelitiasis.